Hallazgos: Vía aérea principal permeable. No se observa focos de condensación. Nódulo de 4 mm en el segmento lingular (imagen 83). Nódulo de 3 mm en el segmento superior del lóbulo inferior derecho (imagen 85). No se observa derrame pleural. Grandes vasos mediastínicos permeables y de calibre conservado. Corazón de tamaño normal. Linfonodos mediastínicos de tamaño normal. Reservorio subcutáneo pectoral derecho con catéter con extremo distal en vena cava superior. Esqueleto torácico sin lesiones destructivas evidentes.
Impresión diagnóstica: Pequeños nódulos pulmonares bilaterales de naturaleza indeterminada.